TOMOGRAFÍA COMPUTADA DE TÓRAX

DESCRIPCIÓN DE HALLAZGOS:
Árbol tráqueo-bronquial principal permeable. Pulmones bien insuflados, sin imágenes de condensación. Nódulo de 5 mm en el segmento ápico-posterior del LSI con aspecto de impactación mucosa, y nódulo de 4 mm en el segmento superior del LID, sin cambios significativos respecto a examen previo. No se observa derrame pleural. Grandes vasos mediastínicos de trayecto y calibre normales. Corazón de tamaño normal. Linfonodos mediastínicos de tamaño conservado. Lesiones focales hepáticas hipodensas, la mayor de 26 mm en el segmento VI. Esqueleto torácico sin alteraciones significativas.

IMPRESIÓN:
Pequeños nódulos pulmonares estables respecto a examen previo. Lesiones focales hepáticas hipodensas de naturaleza indeterminada. Se sugiere estudiar con TC de abdomen y pelvis con medio de contraste.